HALLAZGOS: Examen limitado por artefacto de movimiento. Se obtuvo buena representación del tronco y las ramas de la arteria pulmonar. No se observan defectos de llenado sugerentes de trombos. Calibre del tronco de la arteria pulmonar alcanza 2,9 cm. El calibre de la arteria pulmonar derecha es de 23mm. La relación entre el diámetro del ventrículo derecho y el ventrículo izquierdo es menor a 1. Minimo derrame pleural izquierdo. Ya no se identifica foco de condensación del lóbulo inferior izquierdo. Persisten los focos de condensación de la língula y del lóbulo inferior derecho, aumentado estos últimos con respecto a examen previo, asociadas a algunas bronquiectasias. Persisten las densidades centrolobulillares bilaterales, mayores en el lóbulo superior derecho, algunas en disposicion de árbol en brote. No se observa derrame pericárdico. Discreta dilatación de arterias bronquiales. Adenopatías mediastínicas subcarinales y paratraqueales sin cambios. Tubo de traqueostomía a 5,8cm de la carina. Nodulos tiroideos sin cambios.
IMPRESIÓN: Examen negativo para TEP. Focos de condensación múltiples bilaterales, asociados a bronquiectasias y densidades centrolobulillares que son compatibles con un proceso infeccioso multifocal.